Hallazgos: Tráquea y vía aérea central permeable, de calibre normal. Pulmones parcialmente insuflados. En el segmento medial del lóbulo medio se observa un nódulo periférico de 28 mm, con halo en vidrio esmerilado, en contacto con la pleura a nivel del ángulo medial. Hay atelectasia pasiva de ambos lóbulos inferiores debido al derrame pleural, en el espesor de las cuales se reconoce áreas tumefactas e hipodensas de aproximadamente 3 cm en el lóbulo inferior derecho y 28 mm en lóbulo inferior izquierdo. Leve engrosamiento de septos inter lobulillares, inespecífico. Corazón globalmente aumentado de tamaño, sin trombos cavitarios. Derrame pericárdico de leve cuantía, sin evidentes áreas nodulares. Derrame pleural bilateral, de moderada cuantía, con realce. No se observa nódulos o masas pleurales. Las imágenes del abdomen superior no muestran hallazgos significativos. Arteria pulmonar de calibre conservado, sin defectos en sus segmentos proximales. Incidentalmente se observa aumento difuso de tamaño del tiroides. Imagen sugerente de una adenopatía paratraqueal alta derecha, de 12 mm.
Impresión diagnóstica: Nódulo pulmonar del lóbulo medio y áreas tumefactas en el espesor de atelectasias de ambos lóbulos inferiores, que, en el contexto clínico, probablemente corresponden a lesiones neoplásicas, no pudiendo precisar si corresponden a lesiones primarias o secundarias. Derrame pleural bilateral de moderada cuantía. Leve derrame pericárdico. Cardiomegalia global severa. Bocio.